INFORME DE TC DE TÓRAX
HALLAZGOS: Delirium, accidente cerebrovascular, neumonía covid en regresión, descartar tromboembolismo pulmonar. Se compara con imágenes del 10 de julio. Hallazgos. Artefacto por movimiento respiratorio. Adecuado contraste de la arteria pulmonar y sus ramas, defectos de llenado hipodensos centrales en las ramas para los segmentos superior y basal posterior del lóbulo inferior derecho, compatibles con trombos. El tronco arteria pulmonar mide 30 mm. Corazón de tamaño normal, leve cantidad de líquido pericárdico. Calcificaciones en arterias coronarias y aorta descendente. Aorta torácica permeable, con dilatación de la raíz y la porción ascendente, esta última mide 43 mm. Leve derrame pleural izquierdo y laminar derecho, han disminuido. No se observaron adenopatías. Vía aérea principal permeable, con secreciones en la tráquea y bronquio intermedio. Extensas condensaciones peribroncovasculares y periféricas en los lóbulos superiores, lóbulo medio y segmentos superiores de los lóbulos inferiores, acompañadas de leve vidrio esmerilado; si bien la extensión del compromiso ha disminuido levemente, especialmente a izquierda, ahora predominan las condensaciones asociadas a leve dilatación bronquial y signos de disminución de volumen. Enfisema y quistes pulmonares sin cambios. Osteopenia. No se observan lesiones óseas de carácter agresivo. Catéter central periférico derecho con extremo distal en vena braquiocefálica derecha.
IMPRESIÓN DIAGNÓSTICA: Tromboembolismo pulmonar de aspecto agudo segmentario derecho, sin signos de sobrecarga ventricular derecha. Neumonía multifocal, actualmente con predominio condensaciones y algunos signos de organización. Ateromatosis aortocoronaria. Dilatación de raíz aórtica y aorta ascendente. Leve derrame pericárdico, leve derrame pleural izquierdo y laminar derecho, menor que en examen previo.